Hallazgos: Árbol tráqueo-bronquial principal permeable. Bronquiectasias varicosas en ambos lóbulos inferiores con impactacion mucosa de muchas de ellas. Aorta ascedente dilatada (4 cm ), con calcificaciones parietales. Tronco de la arteria pulmonar de calibre normal. Calcificaciones parietales de arterias coronoraias Enfisema bilateral de predominio basal. Banda atelectasica en segmento basal posterior derecho, que en su extremo medial termina en una opacidad nodular de aproximadamente 18 mm de diámetro, cuya naturaleza no es posible precisar. Puede corresponder a parte de la banda atelectasica o bien o un proceso infeccioso inflamatorio asociado. La posiblidad de una lesion neoplasica impresiona poco probable. Nodulos calcificados menores a 5 mm en ambos pulmones, de aspecto benigno. No se observa derrame pleural. Lnfonodos mediastínicos calcificados, de tamano dentro de rangos normales. Corazón de tamaño normal. Vertebra L1 presenta fractura por aplastamiento.
Impresión: Enfisema pulmonar. Bronquiectasias bibasales. Ateromatosis calcical aortica y coronaria. Nodulos pulmonares calcificados de aspecto benigno. Fractura por aplastamiento de la primera vertebra lumbar .